INFORME DE TC DE TÓRAX
HALLAZGOS: Se logra adecuado contraste a nivel de arteria pulmonar y ramas segmentarias. No se observan defectos de llene sugerentes de trombos. Arteria pulmonar a nivel de la bifurcación de calibre normal, mide 22 mm. Cámaras cardiacas de tamaño normal, sin desviación de septo y con relación VD/VI menor a 1. Árbol tráqueo-bronquial principal permeable. Grandes vasos mediastínicos de trayecto y calibre normal. Pulmones adecuadamente insuflados. Se observan múltiples focos nodulares en vidrio esmerilado, bilaterales, algo más confluentes en el lóbulo inferior derecho donde toman un aspecto peribronquial. Leve engrosamiento de los bronquios segmentarios. No se observan condensaciones ni nódulos sospechosos. Atelectasia subsegmentaria basal posterior derecha. No se observa derrame pleural. No se observa linfonodos mediastínicos aumentados de tamaño.
IMPRESIÓN: Examen negativo para TEP. Fenómenos de bronquiolitis multifocales, bilaterales, de aspecto inflamatorio - infeccioso.